TC de tórax
Hallazgos: Árbol tráqueo-bronquial principal permeable. Grandes vasos mediastínicos de trayecto y calibre normal. Nódulo pulmonar alargado, de 7.0 mm en segmento anterior de LSD (imagen 40), parcialmente bien delimitado, con tenue halo de vidrio esmerilado adyacente. No se observa derrame pleural. Adenopatía hiliar derecha de 28 x 19 mm y paratraqueal, de 10 mm. Pequeño foco de relleno alveolar central perihiliar derecho, adyacente a la adenopatía. Corazón de tamaño normal. No se observan lesiones óseas torácicas destructivas. Nódulo tiroideo derecho de 12 mm. Lesión focal hepática de 12 mm, hipodensa.
Impresión: Las alteraciones observadas (nódulo pulmonar y adenopatía hiliar) pueden corresponder a manifestación de una TBC.